Informe de TC de tórax

Hallazgos:
Se logra buena opacificación de la arteria pulmonar y de sus ramas principales, no identificando defectos de llene sugerentes de tromboembolismo pulmonar. Corazón de tamaño normal, con adecuada relación de las cámaras ventriculares. Tronco de la arteria pulmonar de calibre normal, mide 24 mm. Aorta torácica de calibre normal en todos sus segmentos, con pequeña placa mixta en el arco. Pericardio fino, sin derrame. No se aprecia derrame pleural. Vía aérea central principal permeable. Pulmones parcialmente insuflados, con tenues densidades lineales bibasales posiblemente atelectásicas No se observan focos de condensación ni nódulos sospechosos. Linfonodos mediastínicos de tamaño conservado Esqueleto torácico sin lesiones agresivas. Lesiones hepáticas con densidad líquida de hasta 25 mm, con aspecto de quistes.

Impresión:
Estudio sin evidencia de tromboembolismo pulmonar. No se observan signos de neumonía multifocal. Leve ateromatosis aórtica. Quistes hepáticos.